Tomografía computada de tórax
Hallazgos: Árbol traqueo-bronquial principal permeable. No se observan imágenes de condensación. Nódulos sólidos de 6 mm, 3 mm y 2 mm, dos en el segmento apicoposterior del lóbulo superior izquierdo y uno en la língula (imágenes 87, 96 y 161 respectivamente). Pequeños nódulos calcificados derechos menores de 3 mm de diámetro (imágenes 74,75 ,134 y 160), benigno. Opacidades atelectásicas subsegmentarias en lóbulo medio. Superficies pleurales y pericardio sin alteraciones. Leve cantidad líquido pericárdico. Corazón de tamaño normal. Grandes vasos mediastínicos de calibre y trayecto normales. No se observan linfonodos mediastínicos aumentados de tamaño. Pequeño linfonodo para cardíaco derecho de 4 mm. Dos pequeñas imágenes de borde esclerótico en cuarto arco costal derecho, de aspecto no agresivo.
Impresión diagnóstica: Nódulos pulmonares izquierdos, de naturaleza indeterminada.